Tomografía computada de tórax
Hallazgos: Vía aérea principal permeable. El tubo traqueal a 30 mm de la carina. Impactaciones mucosas en la vía aérea distal de los lóbulos inferiores. Ha disminuido la atelectasia del lóbulo inferior derecho, actualmente en banda y han aparecido opacidades nodulares centrolobulillares y de relleno alveolar en el segmento posterior del lóbulo superior derecho y los lóbulos inferiores, mayor a derecha. No se observa derrame pleural. Grandes vasos mediastínicos de calibre normal, arteria subclavia derecha aberrante como variante anatómica. Corazón de tamaño normal. Calcificaciones coronarias. No se observa derrame pericárdico. Linfonodos de tamaño normal. Se instalado un catéter central derecho de inserción periférica con extremo insinuado en vena cava superior y un catéter yugular izquierdo cuyo extremo está en vena cava superior. Sonda enteral avanzada a abdomen. Sin lesiones óseas de carácter agresivo. Posibles rasgos de fractura no desplazados de arco costales anteriores derechos.
Impresión: Nódulos centrolobulillares y focos de relleno alveolar bilaterales de aspecto inflamatorio - infeccioso. Ateromatosis coronaria.